DESCRIPCIÓN DE HALLAZGOS: Árbol traqueo-bronquial principal permeable. Pulmones adecuadamente insuflados, no se observan focos de condensación. Dos nódulos pulmonares en el segmento apico-posterior del LSI y Segmento medial del LM, menores de 2 mm de características benignas. Corazón de tamaño normal. Ateromatosis cálcica de arterias coronarias. Superficies pleurales y pericardio sin alteraciones. Grandes vasos mediastínicos de trayecto y calibre normales. Calcificaciones parietales la aorta torácica y troncos supra-aórticos. No se observan linfonodos mediastínicos aumentados de tamaño. Esqueleto torácico sin lesiones.
IMPRESIÓN DIAGNÓSTICA: Ateromatosis aorto-coronaria. Nódulos pulmonares benignos.